Hallazgos:
Vía aérea principal permeable. Pequeño divertículo traqueal posterolateral derecho. No se observan imágenes de condensación ni nódulos sospechosos. Opacidad en vidrio esmerilado predominante, con mayor compromiso en lóbulos inferiores. Asocia la presencia de opacidades reticulares subpleurales de predominio basal. Pequeñas bronquielectasias por tracción de predomino en bases pulmonares. Estudio en espiración muestra escasas áreas de atrapamiento. No hay evidencias de panalización. Comparar con estudio anterior no se observan cambios significativos en la extensión del compromiso pulmonar. Corazón de tamaño normal. Pericardio sin alteraciones. No se observa derrame pleural. Grandes vasos mediastínicos de calibre y trayecto normales. El tronco del pulmonar mide 23 mm. Algunas placas cálcicas en aorta ascendente y descendente. Se observan linfonodos mediastínicos paratraqueales inferiores y subcarinales de hasta 10 mm. Esqueleto torácico sin lesiones de aspecto destructivo infiltrativo evidentes. Cambios degenerativos en columna dorsal baja. Pequeño cálculo renal derecho de 2 mm.

Impresión:
Signos de enfermedad intersticial con incipientes elementos de fibrosis, sin cambios significativos al comparar con estudio previo. Ateromatosis aórtica Nefrolitiasis derecha.